TOMOGRAFÍA COMPUTADA DE TÓRAX
HALLAZGOS: Árbol tráqueo-bronquial principal permeable. Grandes vasos mediastínicos de trayecto y calibre normales. No se observa imágenes de condensación ni neumotórax. Opacidades nodulares y en vidrio esmerilado de hasta 7 mm en la periferia del lóbulo medio, lóbulo inferior derecho, segmento anterior del lóbulo superior izquierdo y língula, asociadas a áreas de engrosamiento septal, más evidente en el lóbulo superior izquierdo. Derrame pleural laminar derecho. Corazón de tamaño normal. Linfonodos paracardiaco derecho y gastrohepáticos de hasta 10 mm. Engrosamiento parietal difuso del estómago, asociado a leve aumento de atenuación del tejido adiposo circundante, engrosamiento nodular del peritoneo y moderada cantidad de líquido libre.
IMPRESIÓN: Los hallazgos descritos en el parénquima pulmonar pueden estar en contexto de linfangitis carcinomatosa. Engrosamiento parietal gástrico difuso de aspecto neoplásico asociado a signos de carcinomatosis peritoneal. Derrame pleural laminar derecho.